Informe de TC de tórax

Hallazgos:
Examen técnicamente adecuado, con buena opacificación de la arteria pulmonar y sus ramas. No se observan defectos de llene en el árbol arterial pulmonar compatibles con trombos. Tronco de la arteria pulmonar de 22 mm de diámetro. Cámaras cardiacas de tamaño conservado, con relación VD/VI < 1. Grandes vasos mediastínicos sin alteraciones. No se observan linfonodos mediastínicos aumentados de tamaño. Pericardio sin alteraciones. Se aprecia un engrosamiento pleural nodular difuso derecho que compromete el plano cisural, con presencia de leve derrame pleural ipsilateral. Superficies pleurales izquierdas sin alteraciones. Árbol traqueo-bronquial principal permeable. Condensación con broncograma aéreo en el segmento posterior del lóbulo superior derecho. Atelectasias subsegmentarias de los segmentos basales derechos. Se identifican algunos nódulos pulmonares bilaterales, el mayor de ellos ubicado en la língula mide 5 mm (Imagen 181). Masa de partes blandas de aspecto multinodular infiltrativo en la pared torácica superior derecha que compromete planos subcutáneos musculares, óseo (el aspecto lateral del quinto arco costal derecho) hasta infiltrar la pleura.

Impresión diagnóstica:
Examen sin evidencias de tromboembolismo pulmonar. Difuso de engrosamiento pleural derecho asociado a leve derrame, de aspecto neoplásico. Masa de partes blandas de aspecto metastásico en la pared torácica superior derecha, según lo descrito. Condensación del segmento posterior del lóbulo superior derecho de aspecto inflamatorio infeccioso, no se puede descartar compromiso neoplásico subyacente. Se sugiere controlar posteriormente. Atelectasias subsegmentarias basales derechas. ATENDIENDO CLINICOS